TC de tórax
Hallazgos: Examen técnicamente adecuado, con buena opacificación de la arteria pulmonar y sus ramas. No se observa defectos de llene sugerentes de trombos. Tronco de la arteria pulmonar de calibre normal, mide 28 mm. Dilatación de la aorta ascendente, mide aproximadamente 40 mm. Resto de los grandes vasos mediastínicos permeables. Ateromatosis aortocoronaria y de troncos supraaórticos. Leve dilatación de las cámaras derechas, con relación VD/VI cercana a 1. No se observa derrame pericárdico. Adenopatía paratraqueal inferior derecha e hiliares derechas de hasta 10 mm. Vía aérea central permeable. Moderada mayor extensión del compromiso parenquimatoso pulmonar, con aparición de nuevos focos de condensación en LSI y ambos lóbulos inferiores. No se han agregado lesiones óseas de aspecto agresivo.
Impresión: Sin evidencia de tromboembolismo pulmonar. Algunos signos de sobrecarga cardíaca derecha. Dilatación de la aorta ascendente, sin cambios. Mayor extensión del compromiso parenquimatoso pulmonar, con nuevos focos de condensación. Resto sin cambios significativos.